TC de tórax

Descripción de hallazgos:
Se obtiene contraste adecuado de la arteria pulmonar y sus ramas. No se observa defectos de llene sugerentes de trombo. Cámaras cardíacas de tamaño normal. Relación VD/VI menor a 1. Finas bandas atelectasicas en ambos pulmones. Nodulo calcificado de 7 mm de diámetro en el lobulo superior derecho, de aspecto benigno Arbol traqueobronquial permeable. Placas calcificadas en las paredes aorticas. No se observa derrame pleural.

Impresión diagnóstica:
Ateromatosis calcica aortica.